TC DE TÓRAX

ANTECEDENTES:
Nódulo en el lóbulo medio, lesiones en vidrio esmerilado derechas, control. Se compara con tomografía de noviembre de 2018.

HALLAZGOS:
Vía aérea principal permeable, con secreciones en el lumen de la tráquea. Leve engrosamiento parietal bronquial central y leve dilatación bronquiolar en el lóbulo superior derecho. No se observa focos de condensación. Algunas bandas parenquimatosas gruesas periféricas en el pulmón derecho y en el lóbulo inferior izquierdo. Persisten sin cambios significativos las opacidades mal definidas peribroncovasculares en vidrio esmerilado pulmonares derechas. Nódulo sólido periférico en el segmento lateral del lóbulo medio de 5 mm, sin cambios. No han aparecido otros nódulos. No se observa derrame pleural. Grandes vasos mediastínicos permeables y de calibre conservado. Menor calibre de la rama de la arteria pulmonar para el lóbulo superior derecho. Placas de ateroma parcialmente calcificadas parietales aórticas, destacando una placa hipodensa irregular en el arco. Corazón de tamaño normal, no se observa derrame pericárdico. Dilatación de arterias bronquiales hasta 3 mm, se dirigen principalmente hacia el hilio pulmonar derecho. También hay algunas colaterales sistémico-pulmonares desde la arteria frénica derecha e intercostales derechas. Adenopatías paracardíacas derechas de hasta 8 mm. Acuñamiento del cuerpo vertebral T12, con fractura de un segmento posterior, sin desplazamiento significativo y sin compromiso del muro posterior vertebral. Secuela de fractura del tercio lateral de la clavícula izquierda, con pseudoartrosis y angulación de los segmentos óseos. Cambios degenerativos vertebrales multisegmentarios, especialmente cervicales inferiores. Secuelas de fracturas costales anteriores bilaterales. Dilatación de la vía biliar extrahepática, mide 7 mm en el colédoco. Nódulo hipodenso cortical renal derecho de aspecto quístico. Dilatación de algunas venas de la curvatura mayor del estómago, inespecíficas.

IMPRESIÓN DIAGNÓSTICA:
Opacidades en vidrio esmerilado pulmonares derechas y nódulo del lóbulo medio, sin cambios. Estenosis de arteria pulmonar lobar superior derecha, con colaterales sistémico - pulmonares. Ateromatosis aórtica, con placa de aspecto vulnerable en el arco aórtico. Adenopatías paracardíacas derechas. Fractura vertebral dorsal inferior y secuelas de fracturas clavicular izquierda y costales bilaterales.